TC de tórax
Descripción de hallazgos: Examen técnicamente adecuado, con buena opacificación de la arteria pulmonar y sus ramas y de la aorta torácica. No se observan defectos de llene en el árbol arterial pulmonar compatibles con trombos. Tronco de la arteria pulmonar de 27 mm de diámetro. Grandes vasos mediastínicos sin alteraciones. En particular la aorta torácica sin hallazgos sugerentes de disección aórtica, hematoma intramural o ulcera penetrante. Cámaras cardiacas de tamaño conservado, con relación VD/VI < 1. No se observan linfonodos mediastínicos aumentados de tamaño. No se observa derrame pleural. Pericardio sin alteraciones. Árbol traqueo-bronquial principal permeable. Pulmones adecuadamente insuflados, sin imágenes de condensación ni nódulos pulmonares mayores 5 mm de diámetro. Esqueleto torácico sin óseas traumáticas ni destructivas..
Impresión diagnóstica: Examen sin hallazgos patológico.